INFORME DE TC DE TÓRAX
HALLAZGOS: Árbol tráqueo-bronquial principal permeable. No se observa focos de condensación ni nódulos pulmonares mayores de 4 mm. Superficies pleurales y pericardio sin alteraciones. No se observa derrame. Corazón de tamaño normal. Grandes vasos mediastínicos de calibre y trayecto conservado. No se observa linfonodos mayores a 10 mm hiliares ni mediastínicos. Esqueleto torácico sin lesiones destructivas.
IMPRESIÓN: Examen sin hallazgos patológicos.